Hallazgos: Adecuada opacificación de arterias pulmonares y sus ramas. Se observan defectos de llenado, compatibles con trombos, que ocluyen parcialmente el tronco anterior e interlobar de la arteria pulmonar derecha, arteria para el lobulo medio y segmentos basales del lobulo inferior derecho; arteria interlobar izquierda, lingular y rama del segmento basal anteromedial izquierdo. Tronco de arteria pulmonar de calibre normal, mide 2.2 cm. Relación VD/VI menor a 1. Aorta permeable de calibre normal. Corazón de tamaño normal. No se observa linfonodos mediastínicos aumentados de tamaño. Pulmones bien insuflados, sin sombras de condensación ni nódulos. Discreto enfisema centrolobulillar apical bilateral. No se observa derrame pleural.
Impresión: Hallazgos compatibles con tromboembolismo pulmonar bilateral, sin signos de sobrecarga derecha.